TC de tórax
Descripción de hallazgos: Examen con buena opacificación de la arteria pulmonar y sus ramas, artefacto por movimiento cardíaco. No se observa defectos de llene en el árbol arterial pulmonar compatibles con trombos. Tronco de la arteria pulmonar de 27 mm de diámetro. Cámaras cardiacas de tamaño conservado, sin desviación del septo y con relación VD/VI < 1. Aorta de calibre normal. Superficies pleurales y pericardio sin alteraciones. Árbol traqueo-bronquial principal permeable. No se observan imágenes de condensación ni nódulos sospechosos. Atelectasias subsegmentarias basales del lóbulo inferior izquierdo. No se observa linfonodos mediastínicos ni hiliares aumentados de tamaño. Esqueleto torácico sin lesiones de aspecto agresivo. Dilatación de la pelvis renal izquierda, inespecífica, parcialmente visible en estos cortes.
Impresión: Examen sin evidencias de tromboembolismo pulmonar.